Hallazgos: Aorta de calibre normal. No se observa imagen de disección ni hematoma intramural. Arteria pulmonar de calibre normal. Árbol traqueobronquial principal permeable. No se observa linfonodos mediastínicos aumentados de tamaño. Cámaras cardiacas de tamaño normal.
Impresión: Sin evidencias de coartacion aortica